HALLAZGOS:
Árbol traqueo-bronquial principal permeable. Pequeña atelectasia basal derecha. Pulmones adecuadamente insuflados, sin imágenes de condensación ni nódulos. En el segmento basal lateral del LID se identifica aumento de densidad de aspecto residual. Superficies pleurales y pericardio sin alteraciones. Corazón de aumentado de tamaño. Placas calcificadas coronarias. Grandes vasos mediastínicos de trayecto y calibre normales. Ateromatosis aortica y de vasos supraaórticos calcificada. La densidad de la sangre se observa disminuida, lo que sugiere algún grado de anemia. No se observan linfonodos mediastínicos mayores de 10 mm de diámetro menor. Fracturas del 5to 6to y 7mo arcos costales anteriores, con signos de consolidación incipiente. Esqueleto torácico sin lesiones traumáticas ni infiltrativas evidentes.

IMPRESIÓN DIAGNÓSTICA:
Examen sin evidencias de diseminación de su enfermedad de base en el tórax. Cardiomegalia. Ateromatosis calcificada coronaria, aortica y de vasos supraaórticos. Fracturas costales izquierdas.